Tomografía computada de tórax

Hallazgos:
Árbol traqueo-bronquial principal permeable. Nódulo pulmonar de 13 mm con calcificación central gruesa en su interior, en el segmento lingular inferior, sin cambios (imagen 162) No se identifican imágenes de condensación ni nódulos sospechosos. Superficies pleurales y pericardio sin alteraciones. Corazón de tamaño normal. Pequeña calcificación de la válvula aórtica. Grandes vasos mediastínicos de calibre y trayecto normales. Pequeños linfonodos peri-esofágicos de hasta 3 mm, sin variaciones respecto a examen previo. Esqueleto torácico sin lesiones traumáticas ni destructivas. Pequeña hernia de Bochdalek izquierda.

Impresión:
Examen sin evidencias de diseminación torácica. Nódulo pulmonar sin cambios.